TC DE TÓRAX

HALLAZGOS:
Examen técnicamente adecuado, con buena opacificación de la arteria pulmonar y sus ramas. No se observan defectos de llene en el árbol arterial pulmonar compatibles con trombos. No se observan hematomas intramurales, flaps de disección ni úlceras penetrantes. La aorta ascendente mide 32 mm. Algunas placas de ateroma Tronco de la arteria pulmonar de 29 mm de diámetro. Cámaras cardiacas de tamaño conservado, con relación VD/VI < 1. No se observan linfonodos mediastínicos aumentados de tamaño. Algunos de ellos calcificados, inespecíficos. Superficies pleurales y pericardio sin alteraciones. Árbol traqueo-bronquial principal permeable. Pulmones adecuadamente insuflados, sin imágenes de condensación ni nódulos de aspecto sospechoso. Finas bandas atelectásicas bibasales. Esqueleto torácico sin lesiones traumáticas ni infiltrativas evidentes. Glándula tiroides aumentada de tamaño, con calcificaciones gruesas en su espesor.

IMPRESIÓN:
Finas bandas atelectásicas bibasales. Ateromatosis cálcica aórtica. Aumento del tamaño tiroídeo con gruesas calcificaciones. Se sugiere estudio dirigido.